HALLAZGOS:
Pulmones parcialmente insuflados y con artefacto de movimiento. Vía aérea principal permeable. Múltiples nódulos pulmonares bilaterales sólidos de contornos lobulados y distribución aleatoria, con muchas de ellos mayores de 10 mm. El nódulo de mayor tamaño se localiza en la región basal del lóbulo inferior derecho y mide 25 mm. No se observan imágenes categóricas de condensación. Derrame pleural bilateral, de moderada cuantía a derecha y leve a izquierda, este último en algunas regiones posteriores muestra contorno convexo, lo que puede traducir loculación. Engrosamientos pleurales bilaterales, algunos nodulares, más evidentes hacia la regiones superiores de ambos campos pulmonares. Bandas atelectásica bilaterales, con atelectasia parcial del lóbulo inferior izquierdo. Corazón de tamaño aumentado, con mayor dilatación auricular derecha. No se observa derrame pericárdico. Calcificaciones en vasos coronarios. Dilatación del tronco de la arteria pulmonar, mide hasta 36 mm. Aorta torácica de calibre límite normal alto, mide 40 mm en segmento ascendente. Ateromatosis mixta de la aorta torácica y de troncos vasculares supraaórticos, con algunas placas de superficie regular en el arco aórtico. Múltiples adenopatías mediastínicas e hiliares bilaterales y paracardíacas derechas, algunas con centro hipodenso, de hasta 18 mm en los grupos paratraqueal inferior derecho y subcarinal. Pequeñas imágenes líticas en cuerpos vertebrales, no caracterizables dado su pequeño tamaño.

IMPRESIÓN:
Múltiples nódulos pulmonares bilaterales aspecto metastásico, asociado a numerosas adenopatías mediastínicas e hiliares y engrosamiento pleural lateral. Derrame pleural bilateral, moderado a derecha y leve a izquierda. Cardiomegalia. Dilatación de la arteria pulmonar. Ateromatosis aortocoronaria y de vasos supraaórticos.